Hallazgos: Se obtuvo buena representación del tronco y las ramas de la arteria pulmonar. Pequeño defecto de llene endoluminal a nivel del origen de la rama para el segmento basal posterior del lóbulo inferior derecho. Calibre del tronco de la arteria pulmonar alcanza 2,4 cm. Cardiomegalia global. La relación entre el diámetro del ventrículo derecho y el ventrículo izquierdo es menor a 1. No se observa derrame pericárdico ni derrame pleural. A nivel del parénquima pulmonar no observo focos de condensación. Engrosamiento intersticial peribroncovascular,, con presencia de linfoadenopatías hiliares. Banda atelectásica basal derecha. El calibre de las arterias bronquiales se encuentra dentro de lo normal.
Impresión: Imagen sugerente de tromboembolismo en el origen de la rama de la arteria pulmonar para el segmento basal posterior derecho.